Descripción de hallazgos: Vía aérea principal permeable. Pequeño nódulo en la pared lateral izquierda de la tráquea superior, posiblemente corresponda a secreciones. No se observa focos de condensación. Pequeño nódulo pulmonar de 4 mm en la língula (imagen 74). No se observa derrame pleural. Grandes vasos mediastínicos de calibre conservado, con calcificaciones parietales en aorta y troncos supraaórticos. Corazón de tamaño conservado. Calcificaciones en arterias coronarias. Linfonodos mediastínicos de tamaño normal. Esqueleto torácico sin lesiones destructivas.
Impresión: Ateromatosis aortocoronaria y de troncos supraaórticos.